Hallazgos: Se logra adecuado contraste a nivel de arteria pulmonar y sus ramas segmentarias. Se identifican defectos de llene endoluminales compatibles con trombos en relación a las ramas derecha e izquierda de la arteria pulmonar, con compromiso de los segmentos anterior y posterior del lóbulo superior derecho, lóbulo medio e inferior derecho, segmento anterior del lóbulo superior izquierdo, língula y segmento superior del lóbulo inferior izquierdo. Arteria pulmonar de calibre normal, mide hasta 27 mm de diámetro máximo. La relación ventrículo derecho - ventrículo izquierdo es mayor a 1 y no se observa desviación del tabique interventricular hacia la izquierda. Aorta torácica, troncos arteriales supra aorticos. Corazón de tamaño normal, sin derrame pericardico. Árbol tráqueo-bronquial principal de calibre normal y permeable. En lóbulo medio segmento lateral se identifica foco de vidrio esmerilado. Lesión nodular de base pleural de 6 mm, ubicada en segmento superior del lóbulo superior derecho. No hay derrame pleural ni neumotórax. Adenopatía pretraqueal de 12 mm, precarinales de 8 mm.
Impresión: Tromboembolismo pulmonar masivo bilateral, con signos de sobrecarga ventricular. Adenopatías mediastínicas de naturaleza indeterminada, Foco de vidrio esmerilado en segmento lateral del lóbulo medio que pudiera corresponder a foco de hemorragia pulmonar o a proceso inflamatorio-infeccioso en evolución, correlacionar con antecedentes clínicos. Lesión nodular de base pleural segmento superior del lóbulo superior derecho de naturaleza indeterminada.